Informe de TC de tórax

Descripción de hallazgos:
Traquea y bronquios principales permeables y de calibre normal. En el parénquima pulmonar no se observan focos de condensación ni nódulos. Superficies pleurales normales. Grandes de configuración y calibre conservado. Corazón de tamaño normal. No se observa linfonodos hiliares o mediastínicos aumentados de tamaño. Glándulas supra renales normales. No se identifican lesiones óseas.

Impresión diagnóstica:
Examen sin evidencias de diseminación secundaria intra torácica.